TC DE TÓRAX
DESCRIPCIÓN DE HALLAZGOS: Aorta torácica de calibre y trayecto conservados, sin imágenes sugerentes de disección, trombosis estenosis ni engrosamiento parietal. Ateromatosis calcificada aórtica y de vasos supraaórticos. Tronco de la arteria pulmonar de 21 mm de diámetro. En este estudio no dirigido no se aprecian defectos de llene compatibles con trombos en las ramas de la arteria pulmonar. Corazón de tamaño normal. Pequeña cantidad de líquido pericárdico. Ateromatosis calcificada coronaria derecha e izquierda y del plano valvular aórtico. No se observa neumotórax. Linfonodos mediastínicos de tamaño normal, con algunos linfonodos calcificados. Tráquea y bronquios principales permeables. Pulmones adecuadamente insuflados, sin imágenes de condensación ni nódulos mayores de 5 mm. Opacidades en árbol en brote aisladas en el segmento posterior del lóbulo superior derecho. Atelectasias subsegmentarias aisladas bilaterales de predominio basal. Lesión focal de bordes regulares lobulados y alta densidad en el cuerpo de la primera vértebra lumbar, de aspecto no agresivo. Hernia hiatal mixta.
IMPRESIÓN DIAGNÓSTICA: Examen sin signos de disección aórtica. Ateromatosis aórtica, de vasos supraaórticos y coronaria. Opacidades en árbol en brote aisladas en lóbulo superior derecho, pudiesen tener origen inflamatorio- infeccioso. Hernia hiatal mixta.